Hallazgos: Vía aérea principal permeable. Tubo traqueal a 35 mm de la carina. Han aumentado en extensión y densidad los focos neumónicos bilaterales, actualmente predominando el componente condensante y comprometiendo todos los segmentos pulmonares. Se mantienen extensas opacidades en vidrio esmerilado, las que solo respetan de forma parcial del lóbulo medio y la língula. Persiste la atelectasia parcial del lóbulo inferior derecho. Leve enfisema paraseptal y bula apical derecho sin cambios. Ha aumentado el derrame pleural derecho, actualmente moderado, y se ha agregado leve derrame pleural izquierdo. Corazón de tamaño normal. Pericardio fino. Dilatación del tronco arteria pulmonares sin cambios. Catéter venoso yugular derecho y epicutáneo izquierdo con extremos distales en vena cava superior y epicutáneo derecho con extremo distal en aurícula derecha. Sonda enteral con extremo distal infradiafragmático. Adenopatías axilares bilaterales, de las de mayor tamaño izquierdas, las que presentan centro necrótico y miden hasta 17 mm. Han aparecido adenopatías epipericárdicaa derechas de hasta 12 mm, de mayor tamaño y cervicales bajas izquierdas de hasta 10 mm. No han aparecido lesiones óseas de aspecto agresivo. Resto sin cambios significativos consignar.
Impresión diagnóstica: Progresión de la neumonía multifocal, con mayor extensión y predominio actual del componente condensante. Moderado derrame pleural derecho, de mayor cuantía y aparición de leve derrame pleural izquierdo. Adenopatías axilares bilaterales, de mayor tamaño y con centro necrótico a izquierda, retropectorales y cervicales bajas izquierdas, y epipericárdicas derechas. Resto sin cambios significativos consignar.